Descripción de hallazgos:
Árbol tráqueo bronquial principal permeable. La imagen descrita en examen previo traqueal endoluminal en pared anterolateral derecha que presenta algunas calcificaciones no presenta cambios. Bronquiectasia aislada del segmento apical del lóbulo superior derecho sin cambios respecto a examen previo. Nódulos pulmonares sólidos que miden entre 3 y 10 mm en su diámetro mayor (imágenes 27,30, 39, 75, 84, 98), que se han mantenido estables en número y tamaño respecto a estudio previo. Quiste enfisematoso del lóbulo superior derecho, sin cambios. Opacidades reticulares pulmonares bilaterales de predominio periférico, mayores en la base izquierda. No se observa panalización. No se observa derrame pleural ni pericárdico. Corazón de tamaño normal. Grandes vasos mediastínicos de trayecto y calibre normal. Calcificaciones parietales aórticas y coronarias. Linfonodos mediastínicos e hiliares de hasta 11 mm, sin cambios respecto a examen previo. No se identifican lesiones óseas de aspecto agresivo. Reservorio subcutáneo pectoral izquierdo con catéter con extremo distal en vena cava superior.

Impresión:
Nódulos pulmonares bilaterales sin variaciones respecto a estudio previo. Algunos signos de enfermedad pulmonar difusa con elementos de fibrosis, estables. Adenopatías mediastínicas e hiliares estables. Ateromatosis aórtica y coronaria.